TC de tórax

Hallazgos:
Árbol traqueo-bronquial principal permeable. Bandas atelectásicas bibasales, mayores a izquierda. No se identifica imágenes de condensación ni nódulos mayores de 5 mm. Opacidades centrolobulillares tenues, parcialmente definidas, de predominio en lóbulos superiores , no evidentes en estudio previo. Pericardio sin alteraciones. Ya no se observa derrame pleural. Corazón de tamaño normal. Grandes vasos mediastínicos de trayecto y calibre normales. No se observan linfonodos mediastínicos aumentados de tamaño. Adenopatía axilar derecha sin cambios significativos.. Esqueleto torácico visible sin lesiones traumáticas ni destructivas evidentes.

Impresión:
Tenues opacidades en lóbulos superiores, concordante con proceso inflamatorio - Infeccioso de la vía aérea pequeña (bronquiolitis). Atelectasias subsegmentarias basales,